Informe de TC de tórax

Hallazgos:
En el tercio mediastino visceral, adyacente a la derecha del tercio medio del esófago torácico, a la altura de las venas pulmonares derechas,se identifica burbujas de gas extraluminal asociadas a engroosamiento parietal del esófago evaluable y aumento de la atenuación del tejido adiposo vecino, no observando masas ni colecciones líquidas. Líquido laminar paraesofágico inferior izquierdo. Árbol traqueo-bronquial principal permeable. No se observa imágenes de condensación. Nódulo sólido de 5 mm en el segmento basal lateral del lóbulo inferior derecho (imagen 226). Leve derrame pleural derecho, con densidad líquida, sin signos de loculación. Pericardio sin alteraciones. Corazón de tamaño normal. Grandes vasos mediastínicos de trayecto y calibre normales. Pequeñas adenopatías paratraqueales superiores izquierdas de hasta 8 mm hipodensas y con aumento de densidad del tejido adiposo circundante. No se observa otros linfonodos mediastínicos aumentados de tamaño. Esqueleto torácico sin lesiones de aspecto agresivo.

Impresión:
Signos de rotura esofágica, sin colecciones. Leve derrame pleural derecho.